Informe de TC de tórax
Hallazgos: Árbol traqueo bronquial principal permeable. Se observa enfisema paraseptal y centroacinar en ambos lóbulos superiores. Opacidades reticulares y en vidrio esmerilado de predominio periférico, sin gradiente ápico caudal, asociado a bronquiolectasias. No se observan focos de condensación. Nódulo calcificado de 2 mm en el segmento posterior del lóbulo superior derecho. Superficies pleurales normales Llinfonodos mediastínicos sin alteración Grandes vasos mediastínicos de calibre conservado, permeables. Corazón de tamaño normal. Incidentalmente se observan signos de daño hepático crónico, con cavernomatosis portal, esplenomegalia, cortocircuito esplenorrenal y lesión focal hepática en el segmento VIII, que realza y mide 23 mm de diàmetro.
Impresión diagnóstica: Enfisema pulmonar. Hallazgos compatibles con enfermedad pulmonar intersticial sin características de UIP. Puede corresponder a un DIP. Signos de daño hepático crónico, con lesión focal hepática de mayor tamaño que en resonancia de agosto de 2011 que se sugiere estudiar en forma dirigida.